TC de tórax
Descripción de hallazgos: Vía aérea principal permeable, con secreciones en la tráquea. Traqueostomía, bien posicionada. Engrosamiento liso de la pared de la tráquea en su segmento torácico superior, sin compromiso de la pared membranosa, a la altura del arco aórtico alcanza un espesor anterior de 6 mm, con leve captación del medio de contraste y con aumento de atenuación del tejido adiposo circundante. Moderado a extenso derrame pleural bilateral, con densidad de agua, sin signos de loculación, mayor que en examen previo. Atelectasia completa de los lóbulos inferiores. No se observa focos de condensación. Glándula tiroides levemente aumentada de tamaño, de densidad heterogénea. Grandes vasos mediastínicos permeables y de calibre normal. Placas de ateroma calcificadas parietales aórticas y en troncos supraaórticos. Corazón con dilatación apical del VI, que presenta pared adelgazada e hipodensa. No se observa derrame pericárdico. Calcificaciones en arterias coronarias. Linfonodos mediastínicos e hiliares de hasta 10 mm. Sonda enteral avanzada a estómago. Catéter central derecho con extremo distal en vena cava superior. Sin lesiones óseas de carácter agresivo.
Impresión: Derrame pleural moderado a extenso bilateral, mayor que en examen previo. Engrosamiento parietal traqueal, que puede ser de origen inflamatorio. Ateromatosis aortocoronaria. Secuela de infarto del VI.